Hallazgos: Tráquea y bronquios fuentes permeables. Bronquiectasias difusas bilaterales de tipo varicosas y quísticas, algunas con impactación mucosa asociado a marcado engrosamiento parietal bronquial, con algunas calcificaciones y algunas bandas parenquimatosas lineales bilaterales. Patrón de atenuación en mosaico difuso sin cambios significativos con respeto a estudio previo, sugerente de compromiso de vía aérea pequeña. No se observan focos de condensación. Superficies pleurales y pericárdicas sin alteraciones. Grandes vasos mediastínicos de calibre y trayecto conservado. Corazón de tamaño conservado. Linfonodos mediastínicos de tamaño conservado. No se observan lesiones óseas traumáticas ni sustitutivas.
Impresión: Bronquiectasias centrales bilaterales, sin cambios con respecto a estudio previo.